TC de tórax
Antecedentes: Control post sepsis de foco cervical (absceso + mediastinitis). Se compara con examen del 24-07-2019. Hallazgos.: Árbol traqueobronquial principal permeable. Ha disminuido la cantidad de líquido en el mediastino anterior paracardíaco derecho. Prácticamente se ha resuelto derrame pericárdico.Corazón de tamaño conservado. Disminución del engrosamiento septal interlobulillar liso en lóbulo inferior derecho y de las bandas atelectásicas del LM y LID. No han aparecido focos de condensación. Superficies pleurales sin alteraciones. Se ha resuelto el neumotórax derecho. Grandes vasos mediastínicos de calibre y trayecto conservados. Persiste adenopatía hiliar derecha, sin variación significativa. No se identifican linfonodos mediastínicos mayores de 10 mm. Esqueleto torácico sin lesiones agresivas. Se ha retirado el catéter venoso derecho. Resolución del neumoperitoneo.
Impresión: Control de mediastinitis. Disminución del liquido residual en mediastino. Resolución del derrame pleural bilateral, derrame pericárdico, neumotórax y neumoperitoneo. El resto del estudio sin cambios significativos.